Descripción de hallazgos:
Vía aérea principal permeable, de calibre normal, algunas impactaciones mucosas de la vía aérea distal. Pequeños nódulos de 3 mm en el segmento apical del lóbulo superior derecho (65) posterior del lóbulo superior derecho (123) y en el segmento basal lateral del lóbulo inferior derecho de 4 mm (231 y 294), sin cambios. Nódulo de 7 mm peribroncovascular adyacente a la cisura menor en el segmento anterior del lóbulo superior derecho, también sin cambios (160). Opacidad pulmonar focal subpleural en el segmento basal posterior del lóbulo inferior derecho, alargada, de 3 mm de espesor, que no ha variado significativamente de tamaño. Condensación y áreas de fibrosis focal adyacentes a osteofitos prominentes en el aspecto medial de los lóbulos inferiores, mayor a derecha. Patrón de atenuación en mosaico pulmonar bilateral, compatible con atrapamiento aéreo, especialmente en el lóbulo inferior izquierdo. Aumento de tamaño del lóbulo tiroideo derecho, con un nódulo hipodenso. Grandes vasos mediastínicos de calibre normal. Corazón de tamaño normal, calcificación en arteria DA y en número de la válvula aórtica. No se observa derrame pericárdico. Pequeña hernia hiatal por deslizamiento. No se observa derrame pleural ni adenopatías. Sin lesiones óseas de aspecto agresivo, cambios degenerativos vertebrales con leve anterolistesis de C7.

Impresión:
Signos de bronquiolitis constrictiva. Pequeños nódulos pulmonares y opacidad pulmonar focal subpleural basal a derecha, sin cambios significativos. Nódulo tiroideo derecho. Ateromatosis coronaria. Pequeña hernia hiatal.